HALLAZGOS: Tráquea y bronquios principales permeables. En el parénquima pulmonar persiste sin variación significativa el compromiso intersticial bilateral, caracterizado por la presencia de opacidades lineales irregulares de distribución subpleural, escasas bronquiectasias por tracción y algunas áreas de aumento de densidad en “vidrio esmerilado”. No se observan nódulos pulmonares ni focos de condensación. Ateromatosis aórtica y de arterias coronarias. Corazón de tamaño normal. No se observan linfonodos mediastínicos aumentados de tamaño. Incidentalmente se observan dos cálculos vesiculares.
IMPRESIÓN: Control neumonia intersticial no específica sin cambios significativos al comparar con estudio previo.